TC de tórax
Hallazgos: Traquea y bronquios principales permeables. Patrón de compromiso pulmonar difuso, por áreas parcheadas de vidrio esmerilado y engrosamiento de septos interlobulillares. No se observan signos de atrapamiento aéreo en secuencias espiratorias. Escaso enfisema paraseptal en LSI. Quiste de aspecto enfisematoso en segmento anterior del LSD. Nódulo sólido de 3,5 mm en segmento superior del LID Nódulo sólido de 3 mm en segmento basal lateral del LID Arteria pulmonar de calibre levemente aumentado, mide 30 mm. Aorta de calibre normal, con calcificaciones parietales. Corazón de tamaño normal. Pericardio sin alteraciones. No se observa derrame pleural. Linfonodos hiliares y mediastínicos levemente aumentados de tamaño. Estructura ósea sin alteraciones significativas.
Impresión: Enfermedad pulmonar difusa. Considerar como primera posibilidad neumonia intersticial descamativa (DIP), versus neumonitis por hipersensibilidad. Nódulos pulmonares de naturaleza indeterminada. Leve enfisema pulmonar. Arteria pulmonar de calibre levemente aumentado.